Informe de TC de tórax
Descripción de hallazgos: Vía aérea principal permeable. Engrosamiento difuso de las paredes bronquiales. Secreciones en bronquio fuente derecho. Enfisema pulmonar paraseptal leve y centrolobulillar moderado que permanece estable. Retículo subpleural bibasal con aisladas bronquiectasias por tracción, sin panal, que también está estable. No se observa condensaciones ni nódulos de carácter sospechoso. Tampoco derrame pleural. Calcificaciones parietales aórticas. Dilatación de la raíz aórtica, la región sinusal mide 43 mm. Corazón de tamaño normal, no se observa derrame pericárdico. No se observaron adenopatías. Sin lesiones óseas de carácter agresivo.
Impresión: Enfisema y enfermedad pulmonar intersticial con patrón indeterminado para UIP, estable. Dilatación de la raíz aórtica.